HALLAZGOS:
Vía aérea central permeable. No se observa focos de condensación. Bandas atelectásicas bibasales, mayor a derecha. Dos nódulos en vidrio esmerilado de 6 mm en el segmento apical del lóbulo superior derecho (imagen 100) y el otro de 4 mm ubicado en el segmento lateral del lóbulo medio (imagen 209). Pequeños nódulos pulmonares bilaterales menores de 2 mm calcificados, benignos. Trazas de enfisema centroacinar y leve paraseptal. No se observa derrame pleural ni pericárdico. Corazón de tamaño normal. Grandes vasos mediastínicos de trayecto y calibre normales. Pequeñas placas de ateroma cálcicas en el arco aórtico y aorta descendente. Linfonodo paracardíaco derecho aumentado de tamaño, de 9 mm. No se observa otras adenopatías mediastínicas, hiliares ni axilares. Tampoco se identifica lesiones óseas infiltrativas. Leve espondilosis dorsal. Secuela de fractura del octavo arco costal posterior derecho.

IMPRESIÓN:
Nódulos subsólidos derechos, de naturaleza indeterminada, que se sugiere controlar. Adenopatía paracardíaca derecha. Enfisema pulmonar leve. Ateromatosis aórtica.